TC de tórax
Hallazgos: Árbol traqueo-bronquial principal permeable. Pulmones sin imágenes de condensación ni nódulos mayores a 4 mm. Aéreas de retículo subpleural y bronquioloectasias por tracción periféricos en aspecto anterior del LSI y língula en contexto de cambios post-actínicos. Superficies pleurales y pericardio sin alteraciones. Corazón de tamaño normal. Grandes vasos mediastínicos de trayecto y calibre normales. No se observan linfonodos mediastínicos aumentados de tamaño. Esqueleto torácico sin lesiones traumáticas ni infiltrativas evidentes.
Impresión diagnóstica: Secuelas de neumonitis actínica en el lóbulo superior izquierdo.